Tomografía computada de tórax
Hallazgos: Tráquea y bronquios centrales permeables. Pequeño traqueocele derecho. Secreciones en el lumen bronquial del lóbulo inferior izquierdo y la tráquea. En ambos lóbulos inferiores se observa engrosamiento de paredes bronquiales. En el lóbulo inferior izquierdo se aprecia dilatación bronquial cilíndrica. No se observan foco de condensación ni signos de atrapamiento aéreo. Superficies pleurales normales. Grandes vasos de configuración y calibre conservado. Corazón de tamaño normal. No se observa linfonodos hiliares o mediastínicos aumentados de tamaño. Glándulas suprarrenales sin alteración.
Impresión: Signos de enfermedad inflamatoria bronquial en lóbulos inferiores. Bronquiectasias cilindricas en el lóbulo inferior izquierdo.